DESCRIPCIÓN DE HALLAZGOS: Árbol tráqueo bronquial principal permeable. Tubo endotraqueal con extremo a 66 mm de la carina. Escasa cantidad de secreciones en el lumen traqueal. Persisten las imágenes de condensación y atelectasia que comprometen parcialmente los lóbulos inferiores y las regiones posteriores de los lóbulos superiores. Nódulo pulmonar de 6 mm en segmento anterior del lóbulo superior derecho, sin cambios. No se observa derrame pleural. Grandes vasos mediastínicos de trayecto y calibre normales. Vía venosa central subclavia izquierda con extremo a nivel del tronco venoso braquiocefálico izquierdo. Corazón de tamaño normal. No se observa derrame pericárdico. Linfonodos mediastínicos de tamaño normal. Persiste el aumento de densidad del tejido adiposo en la región cervical inferior, de menor cuantía que en examen previo y con menor compromiso del tejido adiposo mediastínico. No se observa colecciones líquidas ni neumomediastino. Regresión parcial de los signos de edema del tejido adiposo de la pared torácica anterior. Sonda esofágica con extremo en estómago. Nódulo suprarrenal izquierdo de baja densidad, sin cambios.
IMPRESIÓN: Condensación y atelectasia de los lóbulos inferiores, sin cambios significativos. Disminución de los signos de edema del tejido adiposo cervical y mediastínico superior. Resto de examen sin cambios.